Informe de TC de tórax

Hallazgos:
Examen técnicamente adecuado, con una buena opacificación de la arteria pulmonar y sus ramas. No se observan defectos de llene en el árbol arteria pulmonar compatibles con trombos. El tronco de la arteria pulmonar mide 22 mm. de diámetro. La aorta ascendente mide 27 mm. de diámetro. Cámaras cardíacas de tamaño conservado, con adecuada relación VD/VI menor a 1. No se observan linfonodos mediastínicos aumentados de tamaño. Superficies pleurales y pericardio sin alteraciones. Arbol tráqueo bronquial principal permeable. Pulmones adecuadamente insuflados, sin imágenes de condensación ni nódulos. Esqueleto torácico sin alteraciones.

Impresión diagnóstica:
Examen sin evidencias de tromboembolismo pulmonar.